Hallazgos: Examen técnicamente adecuado, con buena opacificación de la arteria pulmonar y sus ramas. No se observan defectos de llene en el árbol arterial pulmonar compatibles con trombos. Vasos intrapulmonares de aspecto serpinginoso, con disminución del calibre de los vasos subsegmentarios de ramas para el segmento posterior del LSD, para el lóbulo medio, para el segmento superior del LID y falta de representación de ramas del segmento basal medial del LID, probablemente en contexto de hipertensión pulmonar crónica. Aumento del diámetro del tronco de la arteria pulmonar, mide 37 mm. No se observa dilatación de las arterias bronquiales. Cámaras cardiacas de tamaño aumentado, con relación VD/VI < 1. Catéter de marcapaso, con extremo en ventrículo derecho. Aorta de calibre normal, con placas de ateroma de aspecto mixto en forma difusa. Como variante anatómica, ambas arterias carótidas comunes se originan de un tronco común derecho. Aumento del tamaño de los linfonodos mediatínicos, de hasta 10 mm de diámetro menor a nivel paratraqueal derecho y de los linfonodos hiliares en forma bilateral, de hasta 7 mm a izquierda. No se observa derrame pleural ni pericárdico. Árbol traqueo-bronquial principal permeable. Tubo orotraqueal a 32 mm de la carina. Engrosamiento peribronquial difuso. Algunas bronquiectasias cilíndricas basales derechas. Focos de condensación en el lóbulo inferior izquierdo, respetando el segmento ántero-medial; en segmento basal posterior y superior del lóbulo inferior derecho; con otros de menor tamaño y confluyentes en el lóbulo superior izquierdo y en la língula, asociados a imágenes centrolobulillares en vidrio esmerilado y a nódulos en árbol en brote. Múltiples fracturas que comprometen el arco anterior de las costilas de la 2 a la 7 en forma bilateral
Impresión: Examen sin evidencias de tromboembolismo pulmonar agudo. Signos de hipertensión pulmonar. Cardiomegalia. Focos de condensación multifocales, asociados a signos bronquiolitis, probablemente en contexto inflamatorio-infeccioso. Adenopatías mediastínicas e hiliares de aspecto reactivo. Ateromatosis mixta de la aorta. Fracturas costales bilaterales.